Tomografía computada de tórax
Hallazgos: Se logra adecuado contraste a nivel de arteria pulmonar y ramas segmentarias. No se observan defectos de llene sugerentes de trombos. Arteria pulmonar a nivel de la bifurcación de calibre normal. Cámaras cardiacas sin desviación de septo y con relación VD/VI menor a 1. Árbol tráqueo-bronquial principal permeable. Grandes vasos mediastínicos de trayecto y calibre normal. Ateromatosis cálcica cororonaria. Pulmones bien insuflados. Condensación atelectasias pasivas bilaterales basales. Aumento del derrame pleural bilateral al comparar con examen previo. No se observa linfonodos mediastínicos aumentados de tamaño. En cortes bajos se observa colelitiasis y signos de daño hepático crónico. Vía venosa yugular derecha con extremo distal en vena cava superior.
Impresión: Examen negativo para tromboembolismo pulmonar. Derrame pleural bilateral de mayor cuantía. Ateromatosis cálcica cororonaria.